TC de tórax

Descripción de hallazgos:
Tráquea y bronquios principales permeables. No se identifican focos de condensación ni nódulos pulmonares. Leve enfisema pulmonar y algunos quistes pulmonares de pared fina. No se identifica derrame pleural ni pericárdico. Corazón de tamaño normal. Grandes vasos mediastínicos permeables y de calibre conservado. No se observan linfonodos mediastínicos, hiliares ni axilares aumentados de tamaño. Tenues imágenes hipodensas en el cuerpo esternal inespecíficas, sin cambios. Focos escleróticos costales, sin cambios. Nódulo dé Schmörl en la plataforma superior de D12, con discreto acuñamiento del cuerpo vertebral, sin cambios. Leve aumento difuso de tamaño de la glándula tiroides. Cambios quirúrgicos de reconstrucción mamaria izquierda.

Impresión:
Enfisema pulmonar. Alteraciones óseas descritas, sin cambios. Bocio leve.